Antecedentes: Cáncer de orofaringe (amígdala) tratado con quimio y radioterapia. Se cuenta con examen de febrero de 2018 para comparar.
Descripción de hallazgos: Vía aérea principal permeable, con algunas secreciones en la tráquea. Leve engrosamiento de las paredes bronquiales. No se observa focos de condensación ni nódulos pulmonares. Opacidades en vidrio esmerilado peribroncovasculares en el segmento basal anteromedial del lóbulo inferior izquierdo. Opacidades reticulares subpleurales anteriores en los lóbulos superiores. No se observa derrame pleural. Grandes vasos mediastínicos permeables. Aumento de calibre de 43 mm de la aorta ascendente. Calcificaciones parietales aórticas. Corazón de tamaño conservado, no se observa derrame pericárdico. No se observa adenopatías mediastínicas, hiliares o axilares. Pequeño nódulo hipodenso tiroideo derecho. No se observa lesiones óseas infiltrativas.
Impresión: Sin evidencias de diseminación torácica. Foco de vidrio esmerilado en el lóbulo inferior izquierdo, de aspecto inflamatorio. Cambios actínicos en lóbulos superiores. Dilatación de aorta ascendente. Ateromatosis aórtica. Pequeño nódulo tiroideo derecho.